Tomografía computada de tórax

Hallazgos:
Árbol traqueo bronquial principal permeable. Escaso neumotórax derecho. Tubo de drenaje pleural que ingresa por el quinto espacio intercostal derecho con extremo distal en región apical del espacio pleural. No se identifica lesiones quísticas ni enfisema en el parénquima pulmonar, No se observa imágenes de condensación. Atelectasias subsegmentarias bibasales. Nódulo subpleural de 4 mm a nivel de la língula (imagen 224). Otro nódulo poligonal subpleural de 4 mm en el lóbulo medio (imagen 219). Derrame pleural laminar derecho. No se observa derrame pericárdico. Corazón de tamaño normal. Grandes vasos mediastínicos de trayecto y calibre normales. No se observa linfonodos mediastínicos aumentados de tamaño. Esqueleto torácico sin lesiones traumáticas ni destructivas. Leve enfisema de partes blandas en la pared torácica derecha, en relación al sitio de entrada del tubo pleural.

Impresión:
Neumotórax laminar derecho. Derrame pleural laminar derecho.